Tomografía computada de tórax
Hallazgos: Examen con artefacto de movimiento respiratorio y adquisición poco inspirada, que degrada la calidad estudio. Árbol traqueo-bronquial principal permeable. En el tercio superior de la tráquea en el aspecto postero-lateral derecho se identifica un traqueocele, con algunas secreciones en su interior. Atelectasia subsegmentarias en língula, lóbulo medio y lóbulos inferiores. Pequeños focos de relleno alveolar periféricos en los segmentos basales posteriores de los lóbulos inferior, mayor a izquierda. Patrón en mosaico bilateral, con opacidades en vidrio esmerilado parcheadas, de predominio central. No se observa nódulos de aspecto sospechoso. Superficies pleurales sin alteraciones, sin derrame. Pericardio fino. Corazón de tamaño normal. Grandes vasos mediastínicos de trayecto y calibre conservados. No se observa linfonodos mediastínicos aumentados de tamaño. Esqueleto torácico sin lesiones traumáticas ni infiltrativas.
Impresión: Sin evidencia de diseminación secundaria. Vidrio esmerilado bilateral y pequeños focos de condensación bilaterales, que podrían estar en contexto de cuadro inflamatorio-infeccioso. Atelectasias subsegmentarias bilaterales.